Informe de TC de tórax

Hallazgos:
Tráquea y bronquios de calibre normal, permeables. Quiste pulmonar aislado de 17 mm en lóbulo inferior izquierdo, que no evidencia engrosamientos nodulares ni parietales en la actualidad. Resolución del nódulo en vidrio esmerilado en el lóbulo superior derecho. No se han agregado nuevas lesiones nodulares pulmonares ni áreas de condensación. No hay evidencias de derrame pleural. Corazón de tamaño normal. Arteria pulmonar de calibre conservado. Aorta calibre y trayecto normales. Tronco vasculares supraaórticos sin alteraciones. En este estudio no contrastado no se observa adenopatías en mediastino. Persiste adenopatía hiliar derecha, de 16 mm de diámetro menor, de menor tamaño respecto del control previo. No se han agregado lesiones óseas.

Impresión diagnóstica:
Adenopatía hiliar derecha, de menor tamaño respecto del control previo. Resolución del nódulo en vidrio esmerilado en el lóbulo superior derecho. Resto sin cambios.